TC DE TÓRAX

DESCRIPCIÓN DE HALLAZGOS:
Vía aérea principal permeable. No se observa foco de condensación ni nódulos sospechosos. Superficie pleural sin alteraciones. Corazón de tamaño normal. No se observa derrame pericárdico. Grandes vasos mediastínicos de calibre y trayecto normales. Escasas placas ateromatosas calcificadas en aorta torácica. No se observa linfonodos mediastínicos aumentados de tamaño. Esqueleto torácico sin lesiones agresivas ni traumáticas. Varices esofágicas.

IMPRESIÓN DIAGNÓSTICA:
Estudio sin evidencia de diseminación en tórax de primario conocido. Ateromatosis aórtica. Varices esofágicas.